TC de tórax

Hallazgos:
Árbol traqueo-bronquial principal permeable. Pulmones de arquitectura conservada, sin imágenes de condensación. Persiste nódulo sólido lingular de 2 mm, sin cambios. Imagen quística del LSI, sin cambios. Atelectasias subsegmentarias bibasales, sin cambios. Superficies pleurales y pericardio sin alteraciones. Corazón de tamaño normal. Grandes vasos mediastínicos de trayecto normal. Persisten signos de trombosis crónica de la vena yugular interna derecha, tronco braquiocefálico derecho y vena cava superior. No se observan linfonodos mediastínicos aumentados de tamaño. Esqueleto torácico sin lesiones. Tiroides aumentada de tamaño, sin cambios.

Impresión:
Examen sin evidencia de diseminación secundaria intratorácica. Trombosis crónica de vena yugular interna, tronco braquiocefálico derechos y cava superior.